Tomografía computada de tórax
Hallazgos: Árbol tráqueo-bronquial principal permeable. Grandes vasos mediastínicos de trayecto y calibre normales. Pulmones bien insuflados, sin imágenes de condensación. Se observan 9 nódulos bilaterales de distintos tamaños, el mayor de aproximadamente 14 mm de diámetro en el segmento basal posterior del lóbulo inferior izquierdo; sin variaciones significativas respecto de examen previo. Todos los nódulos se encuentran estables excepto uno ubicado en el segmento posterior del LII que medía 4 mm y actualmente mide 6 mm Linfonodo subcarinal aumentado de tamaño, mide 20 mm de diámetro menor Grandes vasos mediastínicos de calibre y trayecto conservados. Calcificaciones en arterias coronarias y plano de la válvula aórtica. Corazón de tamaño normal. Leve derrame pericárdico sin cambios. No se observa derrame pleural.
Impresión: Nódulos pulmonares sin variaciones significativas respecto a examen anterior excepto uno de ellos en LII que ha aumentado levemente de tamaño. Adenopatía subcarinal. Ateromatosis calcica aortica y coronaria.